Tomografía computada de tórax
Hallazgos: Árbol traqueo-bronquial principal permeable. Focos de condensación y opacidades en vidrio esmerilado parcheadas de distribución periférica, algunas con morfología en atolón, que comprometen todos los lóbulos pulmonares, en mayor medida los inferiores. En segmentos posteriores de ambas bases se observan bandas parenquimatosas subpleurales. No se observan nódulos sospechosos. Pequeños granulomas calcificados, benignos. Superficies pleurales y pericardio sin alteraciones. Corazón de tamaño normal. Grandes vasos mediastínicos de trayecto y calibre normales. No se observan linfonodos mediastínicos aumentados de tamaño. Tampoco hay evidencia de lesiones óseas de aspecto agresivo.
Impresión: Hallazgos pulmonares altamente sugerentes de neumonía por COVID-19.